Descripción de hallazgos:
Vía aérea principal permeable. No se observan focos de condensación. Tenues opacidades en vidrio esmerilado periféricas en el pulmón izquierdo. No se observa nódulos pulmonares. Superficie pleural lisa, sin derrame. Grandes vasos del mediastino permeables. Corazón con leve aumento de tamaño de la aurícula izquierda. No se observa derrame pericárdico. Reservorio de quimioterapia pectoral derecho, con extremo de catéter en vena cava superior. Linfonodos paratraqueales inferiores e hiliares bilaterales de hasta 11 mm a nivel paratraqueal inferior izquierdo. Linfonodos en cadenas mamarias internas y paracardíacos derechos de hasta 5 mm. Nódulo sólido mamario derecho de 11 mm. Esclerosis del cuerpo vertebral y elementos posteriores de T1, también hay focos escleróticos en el arco costal posterior noveno izquierdo, en cuerpos vertebrales dorsales inferiores y otro redondeado más pequeño en el manubrio esternal.

Impresión diagnóstica:
Adenopatías mediastínicas, hiliares y en cadenas mamarias internas. Focos escleróticos vertebrales, en arco costal izquierdo y esternón, sugerentes de implantes secundarios. Tenue vidrio esmerilado periférico en pulmón izquierdo, inespecífico, posiblemente inflamatorio. Nódulo mamario derecho.